Hallazgos:
Examen limitado por artefacto de movimiento respiratorio. Se logra adecuada opacificación de la arteria pulmonar hasta el nivel segmentario. La arteria pulmonar es de calibre normal a nivel de su tronco principal. Mide aproximadamente 2,5 cm. Grandes vasos mediastínicos de configuración habitual. Calcificaciones en la aorta y las coronarias. Linfonodos mediastínicos de tamaño dentro de límites normales. Arbol traqueobronquial principal permeable y de calibre normal, imagen endoluminal en la tráquea inmediatamente proximal a la carina, hacia la derecha de aproximadamente 6 mm de grosor, podría corresponder a secreciones. Pulmones regularmente insuflados. Leve enfisema de distribución centroacinar. Engrosamiento septal y del insterticio peribroncovascular. No hay evidencias de derrame pleural ni neumotórax. El corazón levemente aumentado de tamaño, con relación de ventrículo derecho-ventrículo izquierdo menor a uno. No hay signos de derrame pericardico.

Impresión:
Examen técnicamente limitado por artefacto de movimiento respiratorio. Signos de edema insterticial, leve enfisema. Cardiomegalia, sin signos de sobrecarga ventricular derecha.